Hallazgos: Tráquea y bronquios principales permeables. Pulmones de arquitectura conservada, no se observan focos de condensación. Nódulo sólido de 3 mm en segmento anterior de lóbulo superior derecho (imagen 95). Superficies pleurales normales, sin derrame. No se observa derrame pericárdico. Linfoadenopatía paratraqueal inferior derecha de 10 mm. En ventana mediastínica, se observa múltiples defectos de llenado centrales en ramas de arterias segmentarias para el lóbulo medio, inferior derecha e inferior izquierda compatibles con tromboembolías pulmonares. Tronco de la arteria pulmonar normal, mide 28 mm. Relación VD/VI menor a 1. Corazón de tamaño normal. Bocio tiroideo con nódulo izquierdo heterogéneo de 28 mm con extensión intratorácica. Esqueleto torácico con cambios degenerativos multisegmentarios dorsales.
Impresión: Signos compatibles con tromboembolismo pulmonar segmentario bilateral. Bocio nodular izquierdo.